TC DE TÓRAX
DESCRIPCIÓN DE HALLAZGOS: Árbol tráqueo-bronquial principal permeable. Grandes vasos mediastínicos de trayecto y calibre normal. Pulmones moderadamente insuflados, sin imágenes de condensación. Nódulo de 4 mm en el segmento apicoposterior del LSI. Dos opacidades nodulares en este mismo segmento menores de 10 mm. No se observa derrame pleural. No se observa linfonodos mediastínicos aumentados de tamaño. Se observan linfonodos en grasa epipericárdica levemente aumentados de tamaño. Calcificación ganglionar mediastínica en la ventana aortopulmonar. Corazón de tamaño normal.
IMPRESIÓN: Nódulo pulmonar izquierdo y opacidades nodulares de naturaleza indeterminada. Linfonodos en grasa epipericárdica levemente aumentados de tamaño.